Tomografía computada de tórax
Hallazgos: Adecuada opacificación de la arteria pulmonar hasta sus ramas secundarias, sin observar imágenes compatibles con trombos. Arteria pulmonar a nivel de su tronco principal mide 26 mm, diámetro normal. Relación ventrículo derecho ventrículo izquierdo menor a uno. Árbol tráqueo-bronquial principal permeable. Persisten imágenes de condensación pulmonar asociado a engrosamiento intersticial bilateral de predominio periférico y basal. Leve engrosamiento pleural derecho Cavidades cardiacas de tamaño limite asociado a leve reflujo de medio de contraste a vena cava superior. No se observa derrame pleural ni peri cardico En mediastino se observa algunos linfonodos paratraqueales - subcarinales calcificados y no calcificados.
Impresión diagnóstica: Examen Negativo para TEP. Leve engrosamiento pleural derecho Resto sin variación con examen previo